Descripción de hallazgos:
Traquea y bronquios principales permeables. Grandes vasos mediastínicos de trayecto y calibre normal. Pequeña placa calcificada parietal en el arco aortico. No se observa linfonodos mediastínicos aumentados de tamaño. Cámaras cardíacas de tamaño normal. Pericardio fino. No se observa derrame pleural.

Impresión diagnóstica:
Examen sin hallazgos patológicos